Tomografía computada de tórax
Hallazgos: Tráquea y bronquios permeables y de calibre normal. Engrosamiento difuso de pared bronquial y en las regiones centrales de ambos pulmones. Atelectasia cicatricial del segmento lateral del lóbulo medio asociado a dilatación bronquial. En ambos pulmones se observan opacidades de aumento de densidad en vidrio esmerilado que predominan en las regiones posteriores y algo más destacado en lado izquierdo. No se observan focos de condensación. Leve derrame pleural bilateral. Grandes vasos de configuración conservada. En el territorio vascular pulmonar no se observan defectos de llene que sugieran tromboembolismo. Corazón de tamaño de tamaño normal. Moderado derrame pericárdico con leve deformación del contorno del ventrículo derecho, puede estar determinado un grado de contrición. Vena cava levemente prominente. Linfonodo paratraqueal derecho levemente aumentado de tamaño mide 1 cm de diámetro, aislado. Aumento de tamaño del lóbulo tiroideo izquierdo con un nódulo en la región inferior de 1,7 cm de diámetro aproximadamente. Glándulas supra renales normales.
Impresión: Moderado derrame pericárdico. Leve derrame pleural bilateral. Las opacidades pulmonares visualizadas pueden corresponder a signos de edema pulmonar, dado el engrosamiento bronquial asociado a estas alteraciones. Atelectasia cicatricial del segmento lateral del lóbulo medio. No se observan signos de tromboembolismo pulmonar. Nódulo tiroideo izquierdo.